Informe de TC de tórax
Hallazgos: Árbol traqueo-bronquial principal permeable. Persiste nódulo de 6 mm en el segmento anterior del lóbulo superior derecho (imagen 63) y las pequeñas densidades nodulares de hasta 4 mm en segmento basal lateral de lóbulo inferior izquierdo (imagen 114), sin cambios significativos. No se observan focos de condensación. Superficies pleurales y pericardio sin alteraciones. Corazón de tamaño normal. Grandes vasos mediastínicos de trayecto normal. El tronco de la arteria pulmonar mide 30 mm. No se observan linfonodos mediastínicos aumentados de tamaño. Esqueleto torácico sin lesiones traumáticas ni infiltrativas evidentes.
Impresión: Pequeños nódulos pulmonares, estables en tamaño.